TC de tórax

Descripción de hallazgos:
Árbol traqueobronquial principal permeable. No se observan nódulos pulmonares sospechosos. Enfisema centrolobulillar y paraseptal leve, tenues opacidades centrolobulillares en lóbulos superiores sugerentes de bronquiolitis respiratoria. Opacidad subpleural que se resuelve colocando de posición compatible con hipoventilación. No se observan focos de condensación ni nódulos. Superficies pleurales y pericardio sin alteraciones. Corazón de tamaño normal. Grandes vasos mediastínicos permeables. Placas de ateroma calcificadas y no calcificadas en la pared de la aorta y pequeñas calcificaciones en el territorio de arteria coronaria izquierda. Linfonodos mediastínicos de tamaño normal. No se observan lesiones de aspecto infiltrativo en esqueleto torácico. Cambios osteodegenerativos de la columna dorsal. Escoliosis de convexidad derecha.

Impresión diagnóstica:
Sin evidencia de diseminación torácica. Enfisema pulmonar leve, signos de bronquiolitis respiratoria. Ateromatosis aorto coronaria. Espondilosis dorsal.